Informe de TC de tórax
Hallazgos: Vía aérea principal permeable. El nódulo pulmonar del LII ha aumentado de tamaño, actualmente mide 9 mm. Además se han hecho evidentes la presencia de dos nódulos ubicados en el lóbulo medio de 7 mm y uno de 3 mm en el segmento apicoposterior del LSI. Opacidad nodular apical izquierda de 4 mm. No se observa imágenes de condensación. No se observa derrame pleural ni neumotórax. Grandes vasos mediastinicos de trayecto y calibre conservados. Corazón de tamaño normal. Linfonodos mediastínicos de tamaño normal. Aumento de tamaño del tejido tímico. Reservorio de quimioterapia pared torácica anterior izquierda con catéter con extremo insinuado en aurícula derecha.
Impresión: Nódulo pulmonar izquierdo en control de mayor tamaño que en estudio anterior y aparición de otros nódulos compatibles con implantes secundarios. Probable hiperplasia tímica.